Informe de TC de tórax

Hallazgos:
Árbol traqueo-bronquial principal permeable. Pulmones adecuadamente insuflados, sin imágenes de condensación. Nódulo de 3 mm en el lóbulo medio (imagen 157). Superficies pleurales y pericardio sin alteraciones. Corazón de tamaño normal. Calcificaciones en la válvula aórtica y el anillo la válvula mitral. Aorta torácica y arteria pulmonar de calibre conservado. No se observan linfonodos mediastínicos aumentados de tamaño. Esqueleto torácico sin lesiones destructivas o infiltrativas.

Impresión:
Pequeño nódulo pulmonar derecho inespecífico.